HALLAZGOS: Examen técnicamente adecuado, con buena opacificación de la arteria pulmonar y sus ramas. Defecto de llene compatible con trombo agudo en la arteria pulmonar derecha que se extiende a través de las ramas para el segmento apical y anterior del lóbulo superior derecho determinando obstrucción parcial y obstrucción completa de la rama segmentaria lateral del lóbulo medio. Tronco de la arteria pulmonar de 25 mm de diámetro. Cámaras cardiacas de tamaño conservado, con relación VD/VI < 1. Grandes vasos mediastínicos sin alteraciones. Ateromatosis aórtica. Diminución de tamaño de las adenopatías paratraqueales derechas, actualmente menor de 10 mm. Superficies pleurales y pericardio sin alteraciones. Árbol traqueo-bronquial principal permeable. Diminución de tamaño de las opacidades en vidrio esmerilado con leve aumento del relleno alveolar engrosamiento intralobulillar. Persisten las bandas parenquimatosas subpleurales en ambas lóbulos inferiores con aparición de algunas bandas en lóbulos superiores. Esqueleto torácico sin lesiones.
IMPRESIÓN DIAGNÓSTICA: Tromboembolismo pulmonar de aspecto agudo de la arteria pulmonar derecha sin signos de sobrecarga derecha. Disminución de tamaño de las condensaciones con presencia de bandas parenquimatosas.